Informe de TC de tórax
Hallazgos: En el territorio vascular pulmonar no se observan evidentes defectos de llene que sugieran tromboembolismo. El tronco de la arteria pulmonar mide 31 mm. Corazón dentro de límites normales. La relación ventrículo derecho - ventrículo izquierdo es menor de 1. Aorta torácica de trayecto y calibre conservado. Ateroesclerosis aórtica y coronaria. Linfonodos mediastínicos levemente aumentados de tamaño, algunos parcial o totalmente calcificados. Aumento de calibre de arterias bronquiales. Traquea y bronquios permeables. Cambios cicatriciales en los lóbulos superiores con retracción y dilatación bronquial. Ocupación del espacio aéreo de las regiones apicales de aspecto cicatricial. Focos de relleno alveolar bilateral, de distribución parcheada, más destacado en el segmento posterior del lóbulo inferior izquierdo. No se observan signos de cavitación. Leve derrame pleural izquierdo. No se observan lesiones óseas destructivas.
Impresión diagnóstica: Examen sin evidencia de tromboembolismo pulmonar. Cambios cicatriciales en las regiones superiores asociado a bronquiectasias. Focos de condensación pulmonar bilateral con aspecto de un compromiso inflamatorio - infeccioso. Leve aumento de calibre del tronco de la arteria pulmonar.